TC de tórax

Hallazgos:
Árbol traqueobronquial permeable, con algunas calcificaciones de la pared traqueal y engrosamiento bronquial difuso. Algunas bronquiectasias cilíndricas en la língula. Atelectasia del segmento lingular inferior, con bronquiectasias varicosas. Nódulos centrolobulillares con morfología de "árbol en brote", todos los lóbulos pulmonares, con predominio en los lóbulos inferiores, con algunos pequeños focos de relleno alveolar periféricos en el lóbulo inferior derecho. Trazas de enfisema centrolobulillar y paraseptal leve. Pequeños nódulos calcificados en segmento anterior del lóbulo superior derecho, benignos. No se observa nódulos de carácter sospechoso. Cisura incompleta en el lóbulo superior derecho, como variante anatómica. Superficies pleurales y pericardio sin alteraciones. Corazón de tamaño normal. Grandes vasos mediastínicos de trayecto y calibre conservado. Placas aórticas calcificadas y en origen de vasos supraórticos. No se observa adenopatías mediastínicas. Linfonodos calcificados mediastínicos e hiliares derechos. No se observa lesiones de aspecto infiltrativo en esqueleto torácico. Secuelas de fracturas de arco costales anteriores derechos. Pequeña hernia hiatal por deslizamiento. Nódulo hipodenso tiroideo izquierdo. Pequeñas imágenes hipodensas hepáticas de aspecto quístico.

Impresión diagnóstica:
Signos de bronquiolitis infecciosa bilateral. Ateromatosis aórtica y de vasos supraórticos. Pequeña hernia hiatal. Nódulo tiroideo izquierdo. Enfisema pulmonar.